Informe de TC de tórax

Hallazgos:
Árbol traqueo-bronquial principal permeable. Pulmones adecuadamente insuflados, sin imágenes de condensación ni nódulos. Trayectos fibrosos en el parénquima del lóbulo inferior izquierdo asociados a engrosamiento y retracción focal de la pleura basal medial, probablemente post quirúrgicos. Atelectasias subsegmentarias basales izquierdas. Superficies pleurales y pericárdicas sin alteraciones. Corazón de tamaño normal. Grandes vasos mediastínicos de trayecto y calibre normales. No se observan linfonodos mediastínicos aumentados de tamaño. Esqueleto torácico sin lesiones traumáticas ni infiltrativas evidentes. Espondilosis multisegmentaria dorsal.

Impresión diagnóstica:
Examen sin evidencias de diseminación intratorácica. Cambios post segmentectomía pulmonar izquierda.